Informe de TC de tórax

Descripción de hallazgos:
Grandes vasos mediastínicos de trayecto y calibre conservado. Placas de ateroma calcificadas distribuidas principalmente en el cayado aórtico y aorta descendente. Algunas placas en la raíz aórtica y escasas en la aorta ascendente. Calcificaciones parietales en arterias coronarias. Corazón de tamaño normal. Leve derrame pericárdico. Linfonodos hiliares y mediastínicos de tamaño normal. Traquea y bronquios permeables, de calibre conservado. Parénquima pulmonar de estructura normal, sin focos de condensación ni nódulos sospechosos. Colelitiasis como hallazgo incidental.

Impresión:
Ateroesclerosis aórtica y coronaria con las características descritas. Leve derrame pericárdico.